Tomografía computada de tórax

Hallazgos:
Árbol traqueo bronquial principal permeable. Parénquima pulmonar de estructura conservada, sin focos de condensación ni nódulos pulmonares mayores a 3 mm. Superficies pleurales sin alteraciones. Grandes vasos mediastinitos de calibre normal. Calcificaciones parietales aórticas y coronarias. Corazón de tamaño normal. Pericardio sin alteraciones. No se obsevan linfonodos mediastínicos mayores a 10 mm. Cambios degenerativos columna dorsal y curvatura de convexidad a izquierda

Impresión:
Ateromatosis cálcica aórtica y coronarias.